Informe de TC de tórax
Hallazgos: Examen técnicamente adecuado, con buena opacificación de la arteria pulmonar y sus ramas. No se observan defectos de llene en el árbol arterial pulmonar que sugieran trombos. Tronco de la arteria pulmonar de 24 mm de diámetro. Cámaras cardiacas de tamaño conservado, con relación VD/VI < 1. No observo derrame pericárdico. Ateromatosis cálcica de arterias coronarias. Grandes vasos mediastínicos de trayecto normal. Dilatación de la aorta ascendente, mide 42 mm de diámetro. Ateromatosis parcialmente calcificada de la aorta. No se observan adenopatías mediastínicas. Pequeñas adenopatías cervicales inferiores izquierdas Derrame pleural bilateral moderado, algo mayor a izquierda. Árbol traqueo-bronquial principal permeable. Algunas secreciones en tráquea y bronquios fuente. Enfisema centroacinar leve. No se identifican focos de condensación ni nódulos sospechosos. Atelectasias pasivas segmentarias en lóbulos inferiores. Esqueleto torácico sin traumáticas ni destructivas. Tiroides aumentada de tamaño con nódulo en istmo de 9 mm. Sonda de alimentación cursando por esófago y asas intestinales.
Impresión diagnóstica: Examen sin evidencias de tromboembolismo pulmonar. Dilatación aneurismática de la aorta ascendente. Ateromatosis aórtica y de arterias coronarias. Derrame pleural bilateral. Enfisema centroacinar leve. Bocio nodular.